TC de tórax

Hallazgos:
EPOC exacerbada, Obs neoplasia pulmonar, tabaquismo activo (IPA 80). Hallazgos. Vía aérea principal permeable, con engrosamiento difuso de las paredes y secreciones en el lumen de la tráquea. Algunas bronquiectasias cilíndricas en lóbulo medio y língula, con tapones mucosos periféricos. Atelectasia parcial de los segmentos medial del lóbulo medio y lingular inferior. No se observa focos de condensación. Pequeños focos de vidrio esmerilado peribroncovasculares en los lóbulos superiores. Densidades centrolobulillares pequeñas difusas bilaterales, comprometen todos los lóbulos pulmonares, mayores en lóbulo medio y língula, algunas con morfología en "árbol en brote". No se observa derrame pleural ni nódulos de carácter sospechoso. Grandes vasos mediastínicos de calibre conservado. Calcificaciones parietales aórticas y en troncos supraaórticos. Corazón de tamaño normal, calcificaciones coronarias. No se observa derrame pericárdico. Pequeña hernia hiatal por deslizamiento. No se identificaron adenopatías. Hernia de la línea media supraumbilical, con contenido adiposo y asas de colon transverso por defecto parietal de aproximadamente 40 mm. Otro defecto más pequeño con herniación de tejido adiposo y cuerpo gástrico también supraumbilical de aproximadamente 30 mm. Adelgazamiento cortical renal izquierda de aspecto cicatricial. Sin lesiones óseas de carácter agresivo.

Impresión:
Signos inflamatorios de la vía aérea pequeña. Enfisema pulmonar leve. Pequeños focos de vidrio esmerilado en lóbulos superiores, posiblemente inflamatorios. Bronquiectasias en lóbulo medio y língula. Ateromatosis aortocoronaria. Hernia hiatal y hernias de la línea media supraumbilical.